TC de tórax
Hallazgos: Examen técnicamente adecuado, con buena opacificación de la arteria pulmonar y sus ramas. No se observan defectos de llene en el árbol arterial pulmonar compatibles con trombos. Tronco de la arteria pulmonar de 28 mm de diámetro. Cámaras cardíacas de tamaño conservado, con relación VD/VI < 1. Grandes vasos mediastínicos sin alteraciones. Adenopatía subcarinal de 13 mm de diámetro menor. Pequeñas adenopat{ias hiliares bilaterales de hasta 8 mm en su di{ametro menor. Superficies pleurales y pericardio sin alteraciones. Árbol traqueo-bronquial principal permeable. Leve engrosamiento bronquial. Bandas atelectásicas basales subsegmentarias bilaterales. Opacidad de base periférica de aspecto atelectásico en el segmento basal lateral del LII. Nódulos pulmonares de hasta 5 mm en lóbulo superior derecho (imágenes 59, 64 y 117), lóbulo medio (imagen 176), lóbulo inferior derecho (imagen 115), lóbulo superior izquierdo (imagen 105) y lóulo inferior izquierdo (imágenes 153 y 120). Esqueleto torácico sin lesiones traumáticas ni infiltrativas evidentes.
Impresión: Examen sin evidencias de tromboembolismo pulmonar. Nódulos pulmonares de naturaleza indeterminada. Opacidad basal izquierda de aspecto atelectásico. Adenopatía subcarinal e hiliares bilaterales de naturaleza indeterninada.